Informe de TC de tórax
Descripción de hallazgos: Via aérea central permeable y de calibre conservado. Se observan 2 nódulos sólidos, el de mayor tamaño mide 10 mm y se ubica en el segmento anterior del LSI (imagen 67) y el otro mide 3 mm y se ubica en el segmento basal posterior del LII (imagen 105). Finas bandas parenquimatosas basales a izquierda. Superficies pleurales y pericardio sin alteraciones. Corazón de tamaño normal. Grandes vasos mediastínicos de trayecto y calibre normales. No se visualizan defectos de llene en arteria pulmonar ni sus ramas. No se observan linfonodos mediastínicos, hiliares ni axilares aumentados de tamaño. Esqueleto torácico sin lesiones traumáticas ni infiltrativas evidentes.
Impresión diagnóstica: Nódulos pulmonares de posible origen secundario.